Hallazgos:
Examen técnicamente adecuado con adecuada opacificación de arteria pulmonar y sus ramas. En control actual han aparecido defectos de llene central para ramas de los segmentos lateral del lóbulo medio, basal posterior del lóbulo inferior derecho y ápicoposterior del lóbulo superior izquierdo. El tronco arterial pulmonar mide 26 mm. Cámaras cardíacas con dilatación de cavidades derechas, particularmente del VD, que no ha variado significativamente. Mínima cantidad líquido pericárdico, sin cambios. Grandes vasos mediastínicos de calibre normal. Ateromatosis aórtica y coronaria. Elongación de vasos supraaórticos. Pectus excavatum sin cambios. Árbol traqueobronquial principal permeable. Comparativamente con tomografía previa ha disminuido el compromiso pulmonar por vidrio esmerilado y también los focos de condensación periférico. Además se ha resuelto el neumotórax derecho. No observo linfonodos mediastínicos aumentados de tamaño. Reservorio de quimioterapia subcutáneo pectoral derecho, con extremo distal del catéter en vena cava superior. Resto sin cambios.

Impresión diagnóstica:
Tromboembolismo pulmonar segmentario bilateral, de aspecto agudo. Dilatación de cavidades cardíacas derechas, que no ha variado significativamente. Disminución del vidrio esmerilado y de los focos de condensación bilaterales. Resolución del neumotórax derecho. Resto sin variaciones significativas.